DESCRIPCIÓN DE HALLAZGOS: Árbol traqueo-bronquial principal permeable. No se aprecia imágenes de condensación ni nódulos pulmonares. Superficies pleurales y pericardio sin alteraciones. Corazón de tamaño normal. Calcificaciones coronarias. Grandes vasos mediastínicos de trayecto y calibre normales. Ateromatosis parcialmente calcificada de la aorta. No se observa linfonodos mediastínicos aumentados de tamaño. Esqueleto torácico sin lesiones infiltrativas. Secuela de fractura de arcos costales anteriores derechos. Pequeñas hernias de Bochdalek bilaterales. Glándula tiroides heterogénea.
IMPRESIÓN DIAGNÓSTICA: Ateromatosis aortocoronaria.